Informe de TC de tórax

Hallazgos:
Árbol traqueo-bronquial principal permeable. Fino retículo, focal, asociado a atenuación en vidrio esmerilado y algunos bronquiolos dilatados, en la periferia del lóbulo medio y el lóbulo superior derecho. Banda parenquimatosa cicatricial apical derecha. Pequeño nódulo de 3 mm en el segmento basal posterior del LII (Imagen 227) y pequeños nódulos subpleurales de hasta 4 mm en segmentos basales del LID. Mínimo enfisema centrolobulillar en LSD. Banda atelectásica en segmento anterior del LSD. Corazón de tamaño normal. Pericardo sin alteraciones. Grandes vasos mediastínicos permeables, de calibre normales. Ateromatosis aórtica y coronaria. No se observan adenopatías mediastínicas o hiliares. Linfonodos cervicales inferiores y axilares normales. Esqueleto torácico con cambios degenerativos multisegmentarios, sin evidencias de lesiones traumáticas ni destructivas. Cambios post quirúrgicos de la mama derecha. Imágenes hipodensas hepáticas, de aspecto quístico.

Impresión:
Pequeños nódulos pulmonares inespecíficos. Leves cambios post actínicos periféricos derechos. Ateromatosis aortocoronaria.